Hallazgos:
Marcapasos bicameral en región pectoral superior izquierda, con electrodos posicionados en aurícula derecha y un segundo electrodo con extremo distal que traspasa la pared del VD y contacta la pared torácica anterior. No se asocia a la presencia de derrame pericárdico, cambios inflamatorios en mediastino anterior, colecciones ni neumotórax. Corazón de tamaño conservado. Calcificaciones coronarias. Aorta torácica de calibre normal, con placas parietales calcificadas en el arco y porción descendente. Troncos supraaórticos permeables y de calibre conservado, con algunas placas parietales calcificadas. Origen de la AC común izquierda desde el tronco braquiocefálico como variante anatómica. Tronco arterial pulmonar de calibre normal. Vía aérea central principal permeable. No se aprecian focos de condensación ni nódulos mayores de 6 mm. Pequeño nódulo de 5 mm en segmento basal lateral izquierdo, inespecífico. Bandas parenquimatosas atelectásicas basales izquierdas y en lóbulo medio. Pequeño defecto pleural posteromedial izquierdo con ascenso de contenido adiposo, no complicado. No se identifican adenopatías en mediastino. Esqueleto torácico sin lesiones destructivas evidentes. Cambios degenerativos en columna dorsal. Nódulo calcificado en el istmo tiroideo.

Impresión diagnóstica:
Signos de perforación de la pared del ventrículo derecho por cable de marcapasos. No se asocia la presencia de derrame, colecciones ni cambios inflamatorios adyacentes. Ateromatosis aortocoronaria y de vasos supraaórticos. Nódulo tiroideo.